Tomografía computada de tórax

Hallazgos:
Árbol traqueo-bronquial principal permeable. Leve engrosamiento de paredes bronquiales segmentarios bilaterales. Persiste un foco de ocupación del espacio aéreo aplanado, de 26 mm en el eje axial, ubicado en segmento lateral de lóbulo superior derecho, de ubicación paracisural menor y que contacta pleura, no capta contraste. No contacta bronquios e impresiona contactar rama segmentaria de vena pulmonar superior derecha. Al comparar con el estudio anterior del de mayo no se observan cambios significativos morfología ni tamaño. Se observan nódulos en vidrio esmerilado, periféricos, bilaterales, el mayor en segmento anterior de lóbulo superior derecho de 7 mm (imagen 110). Pequeña área de enfisema paraseptal derecho. No se observa derrame pleural ni pericárdico. Corazón de tamaño normal. Grandes vasos mediastínicos de configuración normal. Adenopatías pretraqueales inferiores bilaterales, la mayor a izquierda de 13 mm en eje menor. No se observan lesiones óseas traumáticas ni infiltrativas.

Impresión:
Foco de ocupación del espacio aéreo paracisural derecho de naturaleza indeterminada, sin variación significativa respecto a estudio previo. Nódulos en vidrio esmerilado pulmonares bilaterales, de aspecto inespecífico. Adenopatías pretraqueales bilaterales. Leve enfisema paraseptal.